TC de tórax

Descripción de hallazgos:
Árbol traqueo-bronquial principal permeable. Pulmones adecuadamente insuflados, sin imágenes de condensación ni nódulos sospechosos. Superficies pleurales y pericardio sin alteraciones. Corazón de tamaño normal. Calcificaciones coronarias. Grandes vasos mediastínicos de trayecto y calibre normales. Ateromatosis cálcica aórtica y coronaria. No se observan linfonodos mediastínicos ni axilares aumentados de tamaño. Linfonodos epicárdico y retrocrural izquierdo de menor tamaño, miden 5 y 4 mm respectivamente. Esqueleto torácico sin lesiones infiltrativas ni traumáticas. Cambios degenerativos de la columna dorsal. Nódulo tiroideo derecho de 7 mm.

Impresión diagnóstica:
Examen sin evidencias de diseminación torácica. Nódulo tiroideo derecho. Resto del estudio sin cambios significativos.